Informe de TC de tórax
Descripción de hallazgos: Tráquea y bronquios de calibre normal, permeables, con algunas secreciones traqueales. Masa sólida en el segmento superior del lóbulo inferior izquierdo, con compromiso pleural, que mide 37 mm en su diámetro mayor el plano axial (imagen 126), siendo previamente de 30 mm. Se ha agregado discreto foco condensante peribronquial periférico en segmento superior del lóbulo inferior izquierdo. Enfisema pulmonar bilateral moderado, sin cambios. Persiste engrosamiento intersticial perilobulillar y retículo de predominio en ambas bases, asociado a leve vidrio esmerilado y algunas bronquiolectasias por tracción, sin panalización, estable. Diminución de tamaño de nódulos de 8 mm lóbulo superior derecho, midiendo 3 mm en la actualidad y de 5 mm en segmento apicoposterior de lóbulo superior izquierdo midiendo 4 mm en la actualidad. Nódulo de 3 mm segmento superior del lóbulo inferior derecho, sin cambios. Leve derrame pleural bilateral. Corazón de tamaño normal. Arteria pulmonar de calibre conservado. Aorta de calibre de normal, con múltiples placas de ateroma hipodensas de superficie irregular de hasta 5 mm. Ulceración de placa a nivel de la emergencia de arteria subclavia izquierda y el aorta torácica descendente. Secuelas tromboticas en vena yugular interna derecha. Diminución de tamaño de la adenopatía subcarinal, la que mide 15 mm, siendo previamente de 23 mm y de la adenopatía subaórtica que mide 11 mm y previamente medía 13 mm. Adenopatía paratraqueal derecha superior de 30 mm, siendo previamente de 14 mm, infiltra la pared de la tráquea y comprime la vena braquiocefálica derecha. Discreto incremento de tamaño de las adenopatías axilares derechas de 12 mm en la actualidad siendo previamente de 10 mm. Adenopatía supraclavicular izquierda de 11 mm y retrocrurales de 9 mm que no han variado respecto de tamaño respecto del control previo. No se observa adenopatías hiliares. Adenopatías en cadenas mamarias internas de hasta 6 mm, de leve mayor tamaño. Persiste lesión en cuerpo vertebral de T8 operada con fijación posterior transpedicular. No se han agregado nuevas lesiones óseas. Catéter venoso con extremo distal en aurícula derecha, sin cambios.
Impresión: Aumento de tamaño de la masa en lóbulo inferior izquierdo. Se ha agregado pequeño foco de condensación del lóbulo inferior derecho probablemente inflamatorio y leve derrame pleural bilateral. Disminución de volumen de nódulos pulmonares bilaterales. Incremento de tamaño de adenopatía paratraqueal superior derecha y de algunas adenopatías axilares derechas. El resto del estudio sin cambios significativos.